Tomografía computada de tórax

Hallazgos:
Tronco pulmonar y sus ramas con adecuada atenuación con medio de contraste. Tronco pulmonar permeable y diámetro aumentado de tamaño, mide 32 mm. Sus ramas principales y segmentarias se observan permeables, sin defectos de línea sugerentes de trombosis. Corazón de tamaño aumentado, hipertrofia severa asimétrica del VI de predominio en la pared anterior y lateral, dilatación de aurícula izquierda. No hay dilatación del VD. Aorta permeable y de calibre conservado. No se identifican linfonodos mediastínicos, hiliares ni axilares aumentados de tamaño. Derrame pericárdico leve. Derrame pleural moderado a derecha y leve a izquierda. Múltiples focos de condensación bilaterales, de predominio peribroncovascular y periférico asociado a focos parcheadas de vidrio esmerilado peribroncovasculares. Engrosamiento septal bilateral. No se identifican lesiones óseas traumáticas ni destructivas. Hígado y bazo aumentados de tamaño, el bazo mide 14 cm de longitud.

Impresión:
Examen sin evidencia de trombo embolismo pulmonar. Hallazgos sugerentes de miocardiopatía hipertrófica, dilatación de aurícula izquierda. Signos de hipertensión pulmonar. Opacidades pulmonares bilaterales de predominio peribroncovasculares, asociado a engrosamiento septal, impresiona como manifestación de edema pulmonar, no se puede descartar un proceso neumónico sobreagregado. Derrame pleural bilateral, moderado a derecha, leve a izquierda. Derrame pericárdico leve. Hepatoesplenomegalia.